Informe de TC de tórax
Descripción de hallazgos: Árbol tráqueo-bronquial principal permeable. Grandes vasos mediastínicos de trayecto y calibre normal. Pulmones bien insuflados, sin imágenes de condensación. Nódulo calcificado en el segmento apicoposterior del lóbulo superior izquierdo. Nódulo solido de 5 mm en el segmento basal lateral del lóbulo inferior izquierdo. Dos nódulos solido de 6 mm en el segmento lateral del lóbulo medio. Nódulo solido de 4 mm en el segmento lingular inferior. No se observa derrame pleural. No se observa linfonodos mediastínicos aumentados de tamaño. Se visualizan dos adenopatías en hilio izquierdo la mayor de ellas mide 13 mm de diámetro menor, y una adenopatía hiliar izquierda. Corazón de tamaño normal. Cayado aórtico con placas ateromatosas calcificadas.
Impresión: Nódulos pulmonares bilaterales, de aspecto indeterminado. Adenopatías hiliares bilaterales.